Hallazgos:
Árbol traqueo-bronquial principal permeable. No se observa focos de condensación. Pequeño nódulo pulmonar de 2 mm en el segmento apicoposterior del lóbulo superior izquierdo (Imagen 63), sin variación de tamaño. Superficies pleurales y pericardio sin alteraciones. Corazón de tamaño normal. Grandes vasos mediastínicos de trayecto y calibre conservado. No se identifica linfonodos mediastínicos aumentados de tamaño. No se observa lesiones óseas traumáticas ni infiltrativas. Engrosamiento parietal del esófago distal conocido.

Impresión diagnóstica:
Pequeño nódulo pulmonar izquierdo estable. Resto del estudio sin cambios significativos.